Informe de TC de tórax
Hallazgos: Árbol traqueo-bronquial principal permeable. Focos de condensación de ambos lóbulos inferiores, en el segmento superior y basal posterior derechos y los segmentos anteromedial y basal posterior izquierda, asociado a atelectasias subsegmentarias bibasales y lingular. No identifico derrame pleural ni pericárdico. Corazón de tamaño normal. Grandes vasos mediastínicos de trayecto y calibre normales. No se observan linfonodos mediastínicos aumentados de tamaño. Esqueleto torácico sin lesiones de aspecto agresivo.
Impresión: Condensación de ambos lóbulos inferiores, según lo descrito, considerar origen inflamatorio-infeccioso. Hallazgos imagenológicos inespecíficos para neumonía COVID 19.